Informe de TC de tórax

Hallazgos:
Se obtiene constraste adecuado de la arteria pulmonar y sus ramas hasta nivel segmentario. No se observa defecto de llene sugerente de trombo. Camaras cardiacas de tamaño normal. Relacion VD/VI menor a 1. Árbol tráqueo-bronquial principal permeable. Aortas elongada, con abundantes placas parietales calcificadas. Pumones hipoinsuflados, con densidades subpleurales basales y posteriores bilaterales, posiblemente secundarias a la hipoinsuflación. Bula en el lobulo medio.

Impresión:
Examen negativo para tromboembolismo pulmonar.